TC DE TÓRAX

HALLAZGOS:
Traquea y bronquios principales permeables. Discreto aumento de grosor de las paredes bronquiales. Tenues densidades centrolobulillares en los lóbulos superiores, asociadas a imágenes de enfisema centrolobulillar y algunas formaciones quísticas de paredes finas. Escasas bronquiectasias cilíndricas con impactacion mucosa en el segmento basal anteromedial del lóbulo inferior izquierdo. Patrón de atenuación pulmonar en mosaico de predominio en las bases. En imágenes obtenidas en espiración se observa coincidencia de las zonas hiperlúcidas con las zonas de atropamiento aéreo. No se observan focos de condensación ni nódulos. Escasos septos interlobulillares engrosados en ambos pulmones. Bandas atelectásicas en el segmento lingular inferior y lóbulo inferior izquierdo. Grandes vasos mediastínicos de trayecto y calibre normales. Ateromatosis cálcica aórtica y de arterias coronarias. Corazón aumentado de tamaño. Linfonodos mediastínicos discretamente aumentados de tamaño. Deformidad en cuña de vértebras dorsales inferiores por aplastamiento de sus plataformas superiores.

IMPRESIÓN:
Enfisema, densidades centrolobulillares y pequeñas formaciones quísticas, compatibles con enfermedad pulmonar secundaria a tabaco (antecedente de tabaquismo pasivo). Signos de atrapamiento aéreo sugerente de enfermedad de la vía aérea pequeña. Engrosamiento septal interlobulillar posiblemente por congestión pulmonar. Ateromatosis calcica aortica y coronaria.